Hallazgos: Tráquea y bronquios permeables, de calibre conservado. No se observan focos de condensación. Tenue aumento atenuación en vidrio esmerilado con patrón en mosaico bilateral, que se acentúa en espiración. No se observan opacidades reticulares o bronquiectasias por tracción. Superficies pleurales normales. El tronco de la arteria pulmonar es de calibre normal. Leve dilatación de aorta ascendente, mide 40 mm. Calcificaciones parietales aórticas y en arterias coronarias. Corazón de tamaño normal. No se observan linfonodos hiliares o mediastínicos aumentados de tamaño. Leve dilatación esofágica.
Impresión: Sin hallazgos sugerentes de enfermedad pulmonar intersticial. Patrón de perfusión en mosaico con signos de atrapamiento aéreo. Leve dilatación de aorta ascendente. Aterosclerosis aórtica y coronaria. Dilatación esofágica.